Informe de TC de tórax

Descripción de hallazgos:
Árbol traqueo-bronquial principal permeable, con escasas secreciones. Dilatación de estructuras bronquiales del segmento basal posterior del lóbulo inferior izquierdo, las que presentan contenido hipodenso. No se logra identificar su conexión con la vía aérea principal de dicho lóbulo y el parénquima presenta menor densidad y menor número de estructuras vasculares. No se observa focos de condensación. Nódulo sólido de 5 mm con calcificación central en el segmento anterior del LSI (imagen 100, serie 1), benigno. Otro pequeño nódulo de 3 mm en el segmento basal lateral del LII (imagen 191). Mínimo enfisema paraseptal. Superficies pleurales y pericardio sin alteraciones. Corazón de tamaño normal. Grandes vasos mediastínicos de calibre y trayecto normales. Ateromatosis aórtica con calcificaciones en el arco. No se observa linfonodos mediastínicos ni axilares aumentados de tamaño. Esqueleto torácico sin lesiones destructivas ni infiltrativas. Aumento de tamaño tiroideo derecho a expensas de un nódulo heterogéneo que se extiende caudalmente hacia el mediastino superior, que mide 40 x 29 x 20 mm en sus ejes mayores. Algunos pequeños nódulos hipodensos en el lóbulo izquierdo.

Impresión diagnóstica:
Los hallazgos descritos en el segmento basal posterior del lóbulo inferior izquierdo pueden ser de origen secuelar o estar en contexto de atresia bronquial. Bocio nodular. Ateromatosis aórtica.